Descripción de hallazgos: Árbol traqueo-bronquial principal permeable. No se observa focos de condensación. Atenuación en mosaico pulmonar bilateral, caracterizada por opacidades en vidrio esmerilado parcheadas, de distribución más bien central, predominando levemente en lóbulos superiores y áreas de menor densidad con menor calibre de los vasos, que no han variado. No se observa panal ni nódulos pulmonares de carácter sospechoso. Opacidad pulmonar focal periférica con calcificación puntiforme central, en el segmento lateral del lóbulo medio, en contacto con la pleura, de 13 mm, que no ha variado. Atelectasia subsegmentaria basal posterior izquierda. Nódulo poligonal subpleural de 5 mm (77) en segmento apicoposterior del LSI y otro de 2 mm en la língula (160). Superficies pleurales sin alteraciones. Se ha resuelto el derrame pleural. Corazón de tamaño normal, ateromatosis coronaria. No se observa derrame pericárdico. Catéter venoso central izquierdo de inserción periférica con extremo distal en vena cava superior. El tronco de la arteria pulmonar mide 34 mm. El resto de los grandes vasos mediastínicos son de calibre y trayecto normales. Ateromatosis en aorta. Algunas arterias pulmonares segmentarias muestran brusco cambio de calibre. No se observa linfonodos aumentados de tamaño. Espondilosis dorsal y calcificaciones en relación a ligamento longitudinal anterior vertebral. Densa calcificación mamaria izquierda.
Impresión: Resolución del derrame pleural. Signos de hipertensión pulmonar. Patrón de atenuación en mosaico pulmonar bilateral con vidrio esmerilado, inespecífico, pudiera estar dado por enfermedad pulmonar difusa o hipertensión pulmonar. Parece menos probable origen inflamatorio. Ateromatosis aórtica y coronaria. Opacidad pulmonar focal del lóbulo medio, de naturaleza indeterminada.